Informe de TC de tórax

Descripción de hallazgos:
Examen técnicamente adecuado, con buena opacificación de la arteria pulmonar y sus ramas. No se observan defectos de llene en el árbol arterial pulmonar compatibles con trombos. Dilatación del tronco de la arteria pulmonar, mide 31 mm de diámetro. Cámaras cardiacas de tamaño conservado, con relación VD/VI < 1. Grandes vasos mediastínicos sin alteraciones. Árbol traqueo-bronquial principal permeable. Se observan focos de condensación y en vidrio esmerilado, bilaterales, peribroncovaculares y periféricos, de distribución difusa, con predominio en lóbulos superiores. Superficies pleurales sin alteraciones. No se observan linfonodos mediastínicos aumentados de tamaño. Cambios degenerativos de la columna dorsal.

Impresión:
Examen sin evidencias de tromboembolismo pulmonar. Dilatación del tronco de la arteria pulmonar. Focos de condensación y en vidrio esmerilado bilaterales, que pudieran estar en contexto de cuadro inflamatorio-infecciosos. Correlacionar con antecedentes clínicos.